Tomografía computada de tórax
Antecedentes: Síndrome consuntivo. Síndrome de Sgögren. Enfermedad celíaca. Obs linfoma no Hodgkin. Se compara con tomografía del 23 de junio.
Hallazgos: Artefactos de movimiento que limitan la evaluación. Persisten las extensas opacidades nodulares centrolobulillares con morfología de árbol en brote, compatibles con bronquiolitis infecciosa. Areas de menor atenuación en el parénquima pulmonar que sugieren atrapamiento aéreo. Bronquiectasias basales bilaterales. Superficies pleurales normales. Aorta torácica y arteria pulmonar de calibre conservado. Corazón de tamaño normal. Linfonodos mediastínicos e hiliares dentro límites normales. Linfonodos cervicales inferiores y axilares sin alteraciones. Estructura ósea sin lesiones destructivas o infiltrativas.
Impresión: Persistencia del extenso compromiso infeccioso de la vía aérea distal (bronquiolitis infecciosa). Bronquiectasias basales bilaterales. No se observan signos sugerentes de una enfermedad neoplásica en el tórax.